Informe de TC de tórax

Descripción de hallazgos:
Artefactos de movimiento, lo que degrada la calidad de la imagen. Vía aérea principal permeable. Tubo endotraqueal con extremo a aproximadamente a 3 cm de la carina. Ascenso del hemidiafragma derecho. Persisten focos de condensación atelectásicos de los lóbulos inferiores y moderado derrame pleural bilateral, mayor a derecha, sin variaciones significativas respecto a examen previo. No se observa neumotórax. Grandes vasos mediastínicos de trayecto conservado. Aumento de calibre de la arteria pulmonar, mide 35 mm a nivel del tronco. Corazón de tamaño conservado. Linfonodos paratraqueales superiores derechos de hasta 10 mm. Catéteres venosos yugular derecho y subclavio izquierdo, ambos con extremo en vena cava superior. Sonda enteral con extremo infradiafragmático.

Impresión diagnóstica:
Moderado derrame pleural bilateral y focos de condensación atelectásicos de lóbulos inferiores sin variaciones signifcativas respecto a examen previo. Aumento de calibre del tronco de la arteria pulmonar.